TOMOGRAFÍA COMPUTADA DE TÓRAX

DESCRIPCIÓN DE HALLAZGOS:
Tráquea y bronquios principales permeables. No se identifican imágenes de condensación ni nódulos mayores de 5 mm. Grandes vasos mediastínicos de calibre conservado y permeables. Pericardio sin alteraciones. No se observa derrame pleural. Corazón de tamaño normal. No se observan linfonodos mediastínicos ni axilares aumentados de tamaño. Esqueleto torácico sin lesiones de aspecto destructivo ni infiltrativo. Imagen nodular en tejido glandular mamario izquierdo de 23 mm.

IMPRESIÓN DIAGNÓSTICA:
Nódulo mamario izquierdo. Considerar estudio dirigido de estimarse clínicamente necesario.